Informe de TC de tórax
Descripción de hallazgos: Árbol trqueo bronquial principal permeable. Pequeños nódulos pulmonares bilaterales, menores de 5 mm, ya presentes en estudio previo y sin variaciòn. No hay nuevos nódulos pulmonares. No hay derrame pleural. En el mediastino no se observa adenopatías. Aorta y arteria pulmonar de calibre normal. No se demostró derrames pleural ni pericárdico.
Impresión diagnóstica: Control de pequeños nódulos pulmonares, estables, no hay aparición de nuevos nódulos.